Antecedentes clínicos:
Reemplazo valvular aórtico. Síndrome febril sin foco.

Hallazgos:
Tráquea y bronquios permeables. Leve engrosamiento bronquial bilateral. No se observan focos de condensación. Bandas atelectásicas subsegmentarias basales posteriores bilaterales. Superficies pleurales normales, sin derrame. Aorta torácica y arteria pulmonar de calibre conservado. Placas de calcio en la pared aórtica. Corazón de tamaño normal. Válvula aórtica protésica. No se observa derrame pericárdico. Linfonodos hiliares y mediastínicos de tamaño normal. No se observan adenopatías cervicales inferiores y/o axilares. Estructura ósea sin lesiones traumáticas o destructivas. Suturas metálicas esternales.

Impresión diagnóstica:
Bandas atelectásica basales. Reemplazo valvular aórtico. Aterosclerosis aórtica.